Informe de TC de tórax

Descripción de hallazgos:
Árbol tráqueo bronquial principal permeable. Pulmones bien insuflados. No se identifica focos de condensación. Pequeños nódulos calcificados menores a 3 mm en LSD y en el lóbulo inferior izquierdo, benignos. No se identifica nódulos sospechosos. Superficies pleurales y pericardio sin alteraciones. Corazón de tamaño normal. Aorta torácica de trayecto y calibre conservado. Placas de ateroma parcialmente calcificadas en la pared aórtica y en troncos supraaórticos. Aumento de calibre del tronco de la arteria pulmonar, mide 34 mm. No se identifica linfonodos mediastínicos mayores a 10 mm. Esqueleto torácico sin lesiones óseas traumáticas ni destructivas. Pequeños focos de enostosis en las cabezas humerales.

Impresión:
Examen sin evidencias de diseminación torácica de primario conocido. Aumento de calibre de la arteria pulmonar. Ateromatosis aórtica.